Informe de TC de tórax

Descripción de hallazgos:
Árbol tráqueo-bronquial principal permeable. No se observan focos de condesnación, derrame pleural ni neumotórax. No se observa derrame pleural. Fino engrosamiento pleural posterior del lóbulo inferior izquierdo. Grandes vasos mediastínicos de calibre normal, la aorta ascendente mide 30 mm y el tronco de la arteria pulmonar 26 mm. No se observa linfonodos mediastínicos aumentados de tamaño. Corazón de tamaño normal. No se observa derrame pericárdico. Esqueleto óseo torácico sin lesiones significativas.

Impresión:
Sin hallazgos significativos.